TC de tórax

Hallazgos:
Árbol tráqueo-bronquial principal permeable. El patrón micronodular miliar pulmonar ya no es visible, existiendo en el presente control escasas opacidades nodulares, un foco de aumento de la densidad asociado a disminución de volumen pulmonar en segmento ápico-posterior del lóbulo superior izquierdo, y varias atelectasias planas en ambos campos pulmonres. Pequeño foco periférico de condensación basal izquierdo. Persisten algunas lesiones quísticas aisladas en el parénquima pulmonar. Estructuras vasculares mediastínicas de calibre y trayecto normal, no hay adenopatías mediastínicas. Corazón de tamaño normal. Pericardio fino. No hay derrame pleural ni pericárdico. Persiste una lesión lítica con abundante proliferación de partes blandas y fractura patológica del sexto arco costal izquierdo, sin variación significativa. Persisten nódulos tiroideos. La inyección de medio de contraste a través de vía venosa periférica en extremidad superior derecha determinó llene de colaterales de la pared torácica derecha, demostrándose permeabilidad adecuada de la vena subclavia y de la vena cava superior, lo que posiblemente se debe a algún grado de estenosis posicional de la vena subclavia.

Impresión:
Regresión del patrón miliar pulmonar. Pequeños focos periféricos de condensación y atelectasias subsegmentarias bilaterales. Lesión lítica con abundante componente de partes blandas de sexta costilla izquierda.